Hallazgos:
En estas condiciones no se observan defectos de llene sugerentes de trombos en las ramas principales de la arteria pulmonar.Arteria pulmonar aumentada de calibre hasta 43mm. Cámaras cardiacas de tamaño normal, sin desviación de septo y con relación VD/VI menor a 1. Árbol tráqueo-bronquial principal permeable. Grandes vasos mediastínicos de trayecto y calibre normal. Áreas de condensación-atelectasia de los segmentos posteriores basales, posiblemente por hipoinsuflación. Enfisema paraseptal de predominio en lóbulos superiores. Nódulo de 11mm en segmento posterior del lóbulo superior derecho. Adenopatía hiliar izquierda de 11 mm. No se observa derrame pleural. No se observa linfonodos mediastínicos aumentados de tamaño. Corazón aumentado de tamaño.

Impresión:
Examen negativo para tromboembolismo pulmonar. Nódulo pulmonar derecho, inespecifico. Signos de hipertensión pulmonar. Cardiomegalia. Enfisema paraseptal de predominio en lóbulos superiores